TOMOGRAFÍA COMPUTADA DE TÓRAX

DESCRIPCIÓN DE HALLAZGOS:
Árbol tráqueo-bronquial principal permeable. Grandes vasos mediastínicos de trayecto y calibre normal. Tronco de arteria pulmonar de calibre normal, mide 27mm. Pulmones bien insuflados, sin imágenes de condensación. Leve enfisema paraseptal y centrolobulillar de predominio en lóbulos superiores, sin cambios respecto a examen previo. Nódulo sólido de 5 mm en el segmento lateral del LMD, sin cambios. Nódulo sólido de 4 mm en el segmento ápico-posterior del lóbulo superior izquierdo, sin cambios. Nódulo sólido de 2mm, en el segmento posterior del LSD, sin cambios. Nódulos calcificados en LMD de hasta 7 mm. No se observa derrame pleural. Numerosos linfonodos y adenopatías pretraqueales de hasta 13 mm, calcificadas. Corazón de tamaño normal. No se observa derrame pericárdico. Suturas de esternotomía continuas. Extensas calcificaciones parietales de aorta y arterias coronarias. Aumento de volumen tiroideo, a expensas del lóbulo derecho.

IMPRESIÓN:
Control de nódulos pulmonares, de naturaleza indeterminada, sin cambios significativos respecto a examen previo. Enfisema leve. Ateromatosis calcica aortica y de arterias coronarias. Aumento de volumen tiroideo que se sugiere estudiar en forma dirigida.